Descripción de hallazgos:
Vía aérea principal permeable. Múltiples nódulos pulmonares bilaterales, dentro de los cuales destacan: nódulos sólidos de 15 mm en el segmento apical del lóbulo superior derecho (imagen 57), y en el segmento basal posterior derecho de 5 mm (imagen 224) y 7 mm (imagen 235). No se observa focos de condensación. Superficies pleurales y pericardio sin alteraciones. Grandes vasos mediastínicos de trayecto y calibre normales. Múltiples linfonodos mediastínicos aumentados de tamaño, de hasta 8 mm. Esqueleto torácico sin lesiones infiltrativas.

Impresión:
Numerosos nódulos pulmonares bilaterales compatibles con metástasis.